TC de tórax

Antecedentes clínicos:
Neoplasia urotelial. Obs tromboembolismo pulmonar. Sepsis de foco desconocido.

Hallazgos:
En el territorio vascular pulmonar no se observan defectos de llene que sugieran trombos. El tronco de la arteria pulmonar de calibre normal, mide 22 mm. Corazón de tamaño normal. La relación VD - VI es menor de 1. Aorta torácica trayecto y calibre conservado. Catéter venoso en vena cava superior. No se observan adenopatías hiliares o mediastínicas. Tráquea y bronquios permeables. Nódulo de 22 mm en el segmento superior del lóbulo inferior derecho. Nódulo de 18 mm en el segmento ápico posterior izquierdo, adyacente a la cisura mayor. Opacidades hipoventilatorias posteriores basales bilaterales. Derrame pleural marginal bilateral. Ganglios cervical inferior izquierdo aumentado de tamaño, mide 9 mm.

Impresión:
Examen sin hallazgos sugerentes de tromboembolismo pulmonar. Nódulos pulmonares compatibles con metástasis.